Tomografía computada de tórax

Hallazgos:
Árbol traqueo-bronquial principal permeable. Ascenso del hemidiafragma derecho. Cambios postquirúrgicos en el lóbulo inferior derecho. Opacidades reticulares bilaterales y vidrio esmerilado, de distribución peribroncovascular, asociado a bronquiectasias por tracción en segmento anterior del lóbulo superior derecho y a nivel lingular y segmento apicoposterior de lóbulo superior izquierdo. No se observa panalización. Nódulo de 6 mm en segmento basal lateral del lóbulo inferior izquierdo (imagen 153). Nódulo poligonal paracisural derecho, con aspecto de linfonodo intrapulmonar (imagen 136). Enfisema centrolobulillar aislado. Superficies pleurales lisas. No se observa derrame pericárdico. Corazón de tamaño normal. Ateromatosis cálcica de arterias coronarias. Grandes vasos mediastínicos de trayecto y calibre normal. Ateromatosis cálcica de la raíz aórtica, arco aórtico y aorta descendente. No se observa adenopatías mediastínicas. Linfonodos mediastínicos calcificados. Esqueleto torácico sin lesiones traumáticas ni destructivas.

Impresión:
Signos de enfermedad pulmonar intersticial de distribución peribroncovascular bilateral, patrón inconsistente con UIP. Nódulo pulmonar izquierdo de naturaleza indeterminada. Enfisema pulmonar aislado. Ateromatosis cálcica aortocoronaria.